TC de tórax
Hallazgos: Vía aérea principal permeable. Leve engrosamiento y dilatación bronquiolar, más evidente en las bases. Opacidades lineales subpleurales de predominio basal bilateral. Pequeño foco ocupación del espacio aéreo periférico en la región posterior del lóbulo superior derecho. Algunas bronquiectasias aisladas que alcanzan la superficie pleural en relación a las zonas de retículo. No se observa panal. No se identifican nódulos mayores de 5 mm. No se observa derrame pleural. Corazón aumentado de tamaño a expensas de cavidades izquierdas. Pericardio sin alteraciones. Grandes vasos mediastínicos de calibre y trayecto conservados. Placas ateromatosas calcificadas en aorta y vasos supraaórticos. Adenopatías mediastínicas calcificadas. Adenopatía axilar izquierda aislada. Leve dilatación esofágica con pared de grosor normal y ascenso de la unión esofagogástrica al tórax. Esqueleto torácico sin evidencia de lesiones traumáticas recientes ni destructivas. Moderados cambios degenerativos y acentuación de la cifosis de la columna dorsal. Leve aumento de densidad del parénquima hepático concordante con el antecedente de uso de amiodarona.
Impresión diagnóstica: Densidades lineales irregulares bilaterales asociado a leve dilatación bronquial periférica inespecífico que podría estar en contexto de daño inicial por amiodarona. Cardiomegalia Ateromatosis aórtica.